INFORME DE TC DE TÓRAX

HALLAZGOS:
Calcificación moderada de la aorta ascendente en su pared lateral derecha. Calcificación leve del arco y aorta descendente. No hay calcificación de los velos aorticos ni mitrales. En anillo mitral muestra calcificación leve de su aspecto inferior. No hay contacto directo del corazón o los grandes vasos a la pared posterior del esternon, existiendo un plano de clivaje adiposo. Arbol traqueo-bronquial principal permeable. Pequeño foco de condensación en el segmento superior del lóbulo inferior izquierdo asociado a algunas imágenes de relleno alveolar y una imagen quística central de 8 mm con contenido aéreo. Opacidades en vidrio esmerilado periféricas de ambos lóbulos inferiores que impresionan en el contexto de hipoventilación. Leve engrosamiento del intersticio periférico y pequeños focos de consolidación asociado a leve derrame pleural bilateral, mayor a derecha que impresiona en el contexto de congestión pulmonar. No se observa derrame pericárdico. Leve aumento de tamaño cardíaco. Arteria pulmonar de calibre aumentado, mide hasta 31 mm. Resto de vasos mediastínicos de calibre y trayecto conservados. Ateromatosis cálcica aorto-coronaria y de vasos supraaórticos. No se observan linfonodos mediastínicos aumentados de tamaño. Esqueleto torácico sin lesiones óseas traumáticas ni sustitutivas.

IMPRESIÓN DIAGNÓSTICA:
Signos de congestión pulmonar leve. Leve derrame pleural bilateral mayor a derecha. Ateromatosis aorto-coronaria y de vasos supraaórticos.